TC de tórax

Hallazgos:
Contraste adecuado de la arteria pulmonar y sus ramas, no se observan trombos. Corazón y vasos del mediastino sin cambios. Ha aumentado el derrame pleural bilateral, actualmente moderado a masivo, sin signos de loculación, determinando atelectasia completa de los lóbulos inferiores, del lóbulo medio y parcial de los lóbulos superiores. No se observa neumotórax. El resto del examen sin nuevos hallazgos relevantes que consignar.